TC de tórax
Hallazgos: Árbol tráqueo - bronquial principal permeable. Cambios post quirúrgicos de lobectomía inferior izquierda. No se observa focos de condensación ni nódulos sospechosos. Derrame pleural izquierdo laminar, sin engrosamientos pleurales, de aspecto residual, de menor cuantía que en el estudio previo. No se identifica linfonodos mayores de 10 mm hiliares ni mediastínicos. Esqueleto torácico sin lesiones destructivas. Resto del estudio sin cambios.
Impresión diagnóstica: Control de cáncer pulmonar operado, sin evidencias de recidiva local o diseminación intratorácica. Derrame pleural izquierdo laminar, de aspecto residual, de menor cuantía que en estudio previo.